Informe de TC de tórax

Descripción de hallazgos:
Tubo traqueal bien posicionado. Algunas secreciones mucosas traqueobronquiales, en control actual no se observa el tapón mucoso del bronquio fuente derecho. Las imágenes de condensación del lóbulo superior derecho persisten sin variación significativa, con similar extensión y con realce periférico. No se han definido imágenes de abscedación ni tampoco han aparecido nuevos focos de condensación. Han disminuido discretamente las áreas de opacidad en vidrio esmerilado del lóbulo superior derecho. Imágenes parenquimatosas hiperdensas periféricas en relación a los focos de condensación, permanecen sin cambios. Tubo drenaje pleural derecho sin cambios de posición. Adenoma derecho leve cuantía, con discreta disminución. Engrosamiento de las superficies pleurales sin cambios significativos. Atelectasia del lóbulo medio y lóbulo inferior sin variación. Grandes vasos mediastínicos permeables. Adenopatías mediastínicas sin cambios significativos, la de mayor tamaño una paratraqueal inferior izquierda de 11 mm. Las adenopatías cervicales inferiores presentan similar tamaño. Catéter venoso yugular derecho con extremo distal en vena cava superior y línea venosa central izquierda con extremo distal en aurícula derecha. Sonda enteral avanzada al abdomen.

Impresión diagnóstica:
Condensación en el lóbulo superior derecho con el aspecto de un hematoma intraparenquimatoso y que no ha variado significativamente en los controles sucesivos. En particular no se identifican imágenes de abscedación en control actual. Leve derrame pleural derecho de discreta menor cuantía. Atelectasia del lóbulo medio en inferior derecho sin cambios. Se ha resuelto el tapón mucoso en bronquio fuente derecho. Resto del estudio sin variaciones.